Tomografía computada de tórax
Descripción de hallazgos: Examen técnicamente adecuado, con buena opacificación de la arteria pulmonar y sus ramas. Se identifican efecto de llene central de una arteria subsegmentaria del segmento basal posterior del lóbulo inferior derecho, que es compatible con trombo. No se observan otros defectos de llene en el árbol arterial pulmonar compatibles con trombos. No se identifican signos de sobrecarga ventricular derecha. Corazón aumentado de tamaño con cámaras cardiacas de relación VD/VI < 1. Tronco de la arteria pulmonar aumentado de calibre de de 39 mm de diámetro. Grandes vasos mediastínicos sin alteraciones. Leve ateromatosis mixta aórtica, de grandes vasos supraaórticos y coronarias. No se observan linfonodos mediastínicos aumentados de tamaño. No se identifica derrame pleural ni pericárdico. Árbol traqueo-bronquial principal permeable. Pulmones hipoinsuflados, con opacidades en vidrio esmerilado parcheadas, bilaterales, subpleurales y peribroncovasculares en con leve predominio en los lóbulos inferiores. Estas comprometen menos del 50% del parénquima pulmonar. Bandas pulmonares subpleurales en ambos lóbulos inferiores. Se identifica nódulo pulmonar sólido de 13 mm de diámetro, bien definido, en segmento posterior del lóbulo superior derecho (imagen 88) Esqueleto torácico sin lesiones traumáticas ni destructivas. En las porciones visibles del abdomen destaca moderada hidroureteronefrosis izquierda.
Impresión: Defecto de llene compatible con tromboembolismo pulmonar subsegmentario de una rama para el segmento basal posterior del lóbulo inferior derecho. No se identifican hallazgos sugerentes sobrecarga ventricular derecha. Neumonía multifocal con patrón altamente sugerente de neumopatía por Covid 19. Nódulo pulmonar sólido en el lóbulo superior derecho, indeterminado. Aumento de calibre de la arteria pulmonar que puede estar dado por hipertensión pulmonar. Leve cardiomegalia. Ateromatosis aórtico coronaria. Moderada hidroureteronefrosis izquierda.